Tomografía computada de tórax
Descripción de hallazgos: Árbol traqueobronquial principal permeable. No se observan imágenes de condensación. El nódulo sólido en el segmento apicoposterior del lóbulo superior izquierdo ha disminuido significativamente de tamaño, actualmente mide 3 mm (imagen 85) y antes 6 mm. Los otros dos nódulos restantes en segmento apicoposterior del lóbulo superior izquierdo y língula, han disminuido también de tamaño, siendo actualmente de 1 mm (imágenes 96 y 163 respectivamente). Nódulos calcificados derechos benignos. Banda atelectásica subsegmentaria en lóbulo medio. Superficies pleurales y pericardio sin alteraciones. Grandes vasos mediastínicos de calibre y trayecto normales. Corazón de tamaño normal. No se observan linfonodos mediastínicos ni hiliares aumentadas tamaño. Dos pequeñas imágenes de borde esclerótico en cuarto arco costal derecho, de aspecto no agresivo, sin cambios. Reservorio de quimioterapia en región pectoral izquierdo, con extremo distal del catéter en vena cava superior.
Impresión: Nódulos pulmonares izquierdos de menor tamaño en comparación a estudio previo.